Tomografía computada de tórax

Descripción de hallazgos:
Vía aérea central permeable. Traqueocele posterolateral derecho de 11 mm. Cambios postquirúrgicos de lobectomía superior derecha. No han aparecido nódulos sospechosos ni focos de condensación. Pequeños nódulos calcificados bilaterales, benignos. Superficies pleurales y pericardio sin alteraciones. Corazón de tamaño normal. Adherencia de la pared VD y pericardio al esternón. Suturas de esternotomía contínuas. Tronco de la arteria pulmonar mide 30 mm, sin cambios. Resto de los grandes vasos mediastínicos de calibre y trayecto conservado. Calcificaciones parietales en aorta, vasos supraaórticos y coronarios. No se observan adenopatías mediastínicas ni hiliares. Tiroides prominente y de bordes algo nodulares. Pequeña hernia hiatal. Disminución de la densidad hepática en forma difusa. Nódulo suprarrenal izquierdo estable. Actualmente no se observa el pequeño cálculo calicial superior izquierdo. No se identifica lesiones óseas destructivas. Cambios degenerativos en columna dorsal. Secuelas de fractura del 5to y 6to arcos costales derechos.

Impresión:
Sin evidencia de recidiva ni compromiso secundario de neoplasia en control. Esteatosis hepática difusa. Tiroides prominente, se sugiere evaluar dirigidamente con ecotomografía tiroidea. Resto del estudio sin cambios significativos.